INFORME DE TC DE TÓRAX

HALLAZGOS:
Examen técnicamente adecuado, con buena opacificación de la arteria pulmonar y sus ramas. Defecto de llene central en las ramas para los segmentos basal posterior y lateral del lóbulo inferior derecho. Tronco de la arteria pulmonar de 26 mm de diámetro. Cámaras cardiacas de tamaño conservado, con relación VD/VI < 1. Grandes vasos mediastínicos sin alteraciones. No se observan linfonodos mediastínicos aumentados de tamaño. Superficies pleurales y pericardio sin alteraciones. Árbol traqueo-bronquial principal permeable. Pulmones sin imágenes de condensación ni nódulos sospechosos. Áreass de vidrio esmerilado en la base del pulmón derecho. Bandas atelectásicas bibasales. Esqueleto torácico sin lesiones.

IMPRESIÓN:
Tromboembolismo pulmonar agudo para ramas segmentarias del lóbulo inferior derecho, sin sobrecarga ventricular. Áreas de vidrio esmerilado en la base del pulmón derecho, pueden estar en contexto inflamatorio - Infeccioso, parece menos probable focos hemorrágicos. Se sugiere controlar.